Tomografía computada de tórax
Hallazgos: Examen técnicamente adecuado, con correcta opacificación de la arteria pulmonar y sus ramas. No se observan defectos de lleno en el árbol arterial pulmonar. El tronco de la arteria pulmonar mide 29 mm. Corazón de tamaño normal, con cámaras cardíacas con relación VD / VI menor a 1. Leve dilatación de la aorta ascendente alcanzando los 44 mm de diámetro. Grandes vasos mediastínicos de calibre normal, elongados. No se observan adenopatías hiliares ni mediastínicas. Cánula de traqueostomía bien situada. Catéter venoso yugular derecho con extremo distal cervica linsinuandose a derecha Presencia de moderado neumomediastino y enfisema de las partes blandas cervicales, mayor a derecha. Pulmones poco insuflados, con atelectasias completa del lóbulo inferior derecho y parciales del lóbulo superior derecho, del inferior izquierdo y língula. No se observan nódulos de aspecto sospechoso. Leve derrame pleural derecho, aparentemente loculado. Esqueleto torácico sin evidencia lesión ósea traumática ni destructiva.
Impresión: Examen sin evidencia de tromboembolismo pulmonar. Moderado neumomediastino y enfisema de partes cervicales Atelectasias completa del lóbulo inferior derecho y parciales de los lóbulos superior derecho, inferior izquierdo y língula. Leve derrame pleural derecho .